TC DE TÓRAX

DESCRIPCIÓN DE HALLAZGOS:
Tráquea y bronquios principales permeables. Estructuras vasculares mediastínicas de trayecto y calibre normales. No se observa linfonodos mediastínicos aumentados de tamaño. Corazón de tamaño normal. Pericardio fino. Numerosos nódulos pulmonares bilaterales de distribución aleatoria. La mayoría ha aumentado de tamaño. A modo de ejemplo, uno del segmento medial del lóbulo medio mide 9 mm (medía 6) (imagen 178), uno del segmento basal medial del lóbulo inferior derecho mide 9 mm (medía 7 mm) (imagen 195), uno de la língula que mide 8 mm (medía 6 mm) (imagen 186). No se observa derrame pleural.

IMPRESIÓN:
Control CA de colon etapa IV. Aumento de tamaño de los nódulos pulmonares.